Tomografía computada de tórax

Hallazgos:
El nódulo sólido del mediastino anterior ha disminuido de tamaño. Actualmente mide 2 cm en el eje mayor (medía 3.2 cm de diámetro). No se observan linfonodos mediastínicos aumentados de tamaño. El árbol traqueo bronquial principal se observa permeable. Las estructuras vasculares mediastínicas no presentan alteraciones. Insuflación pulmonar adecuada, sin alteraciones. Cámaras cardíacas de tamaño normal.

Impresión diagnóstica:
Disminución de tamaño del nódulo sólido de mediastino anterior.